Hallazgos: Arbol tráqueo bronquial principal permeable. Tenues opacidades focales periféricas en vidrio esmerilado en el segmento anterior del lóbulo superior izquierdo de aspecto inespecífico. No se observa focos de condensación. Nódulo calcificado de aspecto residual en el segmento basal posterior del lóbulo inferior derecho. Fina banda atelectásica en ambas bases. No se observa derrame pleural. Las estructuras vasculares mediastínicas no presentan alteraciones. No se observa linfonodos mediastínicos aumentados de tamaño.
Impresión: Tenues opacidades focales inespecificas en el lobulo superior izquierdo.